Informe de TC de tórax
Descripción de hallazgos: Tráquea y bronquios principales permeables. Imagen quística aérea aislada en situación paraseptal del segmento basal posterior del lóbulo inferior izquierd, mide 17 mm y presenta finos septos en su interior. Adyacente se identifica una pequeña opacidad nodular de 4 mm, de posible origen atelectásico. No se identifican imágenes de condensación. El pequeño nódulo mide esmerilado en segmento anterior del lóbulo de superior derecho (imagen 140). Tenues opacidades en el aspecto posterior de ambos lóbulos inferiores, posiblemente por hipoinsuflación. Granulomas calcificados de hasta 2 mm en el lóbulo superior derecho y lóbulo medio. No se observa derrame pleural. Pericardio sin alteraciones. Corazón de tamaño normal. Grandes vasos mediastínicos permeables y de calibre conservado. Adenopatías paratraqueales derechas y una de mayor tamaño hiliar derecha de 19 mm, con centro hipodenso. Tiroides no visualizada. No se identifican lesiones óseas.
Impresión: Quiste pulmonar aislado en el lóbulo inferior izquierdo. Adenopatías paratraqueales e hiliar derecha, de naturaleza indeterminada. Se sugiere controlar. Pequeño nódulo en vidrio esmerilado, inespecífico.